INFORME DE TC DE TÓRAX
DESCRIPCIÓN DE HALLAZGOS: Vía aérea principal permeable. Escaso enfisema paraseptal apical. En el segmento superior de la língula, adyacente al hilio, se identifica un foco de condensación marginado por vidrio esmerilado, que se extiende hacia el segmento lingular inferior. Nódulo de 7 mm con escaso vidrio esmerilado periférico peribroncovascular en el segmento posterior del lóbulo superior derecho. Superficies pleurales y pericardio sin alteraciones. Discreto engrosamiento pleural apical bilateral. Corazón de tamaño normal. Grandes vasos mediastínicos de calibre y trayecto conservado. Placas marginales calcificadas en el arco aórtico. No se identifica linfonodos mediastínicos aumentada de tamaño. Esqueleto torácico sin evidencia lesiones infiltrativas. Calcificación nodular de 6 mm en lóbulo hepático derecho, inespecífica. Disminución difusa de la densidad hepática compatible con esteatosis.
IMPRESIÓN DIAGNÓSTICA: Condensación lingular y nódulo pulmonar derecho, de aspecto inflamatorio-infeccioso. Dados los antecedentes clínicos, considerar aspergilosis angioinvasiva entre los diagnósticos diferenciales. Leve enfisema pulmonar. Ateromatosis aórtica.